Hallazgos:
Defecto de llene central en las ramas derechas de la arteria pulmonar para los segmentos del lóbulo medio y segmentos basales, compatible con trombos agudos. Otro trombo en rama para segmento apicoposterior izquierdo. La arteria pulmonar es de calibre normal, mide 23 mm de diámetro. Cámaras cardiacas derechas aumentadas de tamaño conservado, con relación VD/VI > 1. Árbol traqueo-bronquial principal permeable. No se observan imágenes de condensación ni nódulos sospechosos. Algunas atelectasias lineales basales. Superficies pleurales y pericardio sin alteraciones. Resto de grandes vasos mediastínicos de trayecto y calibre normales. Ateromatosis de aorta ascendente y descendente, arco aórtico y vasos supraaórticos. No se observan linfonodos mediastínicos aumentados de tamaño. Dos nódulos tiroideos parcialmente calcificados derechos, de hasta 11 mm.

Impresión diagnóstica:
Tromboembolismo pulmonar derecho, de aspecto reciente, en las ramas para los segmentos del lóbulo medio y segmentos basales y en rama para segmento apicoposterior izquierdo con signos de sobrecarga derecha. Atelectasias y lineales basales bilaterales. Ateromatosis aórtica y de vasos supraaórticos. Nódulos tiroideos.